Tomografía computada de tórax

Descripción de hallazgos:
Tubo traqueal en situación baja, a 10 mm de la carina Derrame pleural bilateral moderado con atelectasia pasiva del segmento posterior del LSD, apicoposterior del LSI y de ambos lóbulos inferiores. Superficie pleural sin engrosamiento evidente ni realce tras la administración de contraste. Grandes vasos mediastínicos sin alteraciones. La arteria pulmonar mide 28 mm, aorta ascendente 29 mm y la aorta descendente 23 mm. Linfonodos mediastínicos de tamaño normal. Corazón de tamaño normal. Pericardio sin alteraciones. Lesión esclerótica de 13 mm, bien definida en cuerpo vertebral T10, compatible con foco de enostosis. Vías venosas en vena cava superior. Sonda enteral avanzada al abdomen.

Impresión:
Derrame pleural con atelectasia pasiva de lóbulos inferiores y segmentos posteriores de lóbulos superiores.